TOMOGRAFÍA COMPUTADA DE TÓRAX
DESCRIPCIÓN DE HALLAZGOS: Traquea y bronquios principales permeables, secresiones en bronquio lobar inferior izquierdo. Pulmones bien insuflados .No se observan focos de condensación. Persiste nódulo paracisural izquierdo de 3 mm sin cambios. Superficies pleurales normales. Grandes vasos de configuración y calibre normal. La aorta ascendente mide 32 mm y la aorta descendente 24 mm. El tronco de la arteria pulmonar principal mide 23 mm. Corazón de tamaño normal. Linfonodos mediastínicos menores a 10 mm..
IMPRESIÓN: Pequeño nódulo paracisural izquierdo sin cambios.